Hallazgos:
Vía aérea principal permeable. Retículo cortical en el aspecto basal posterior y medial de ambos lóbulos inferiores, asociado a algunas bronquiolectasias por tracción, de predominio a derecha. También estos hallazgos se observan en menor medida en lóbulo medio que língula, sin cambios significativos respecto al previo. Atelectasias subsegmentarias son de predominio basal bilateral, sin cambios. Nódulos en esmerilado puro de lóbulo superior izquierdo de 5 mm (imagen 30, 18) sin cambios. Superficies pleurales sin alteraciones. No se observa derrame pericárdico. Corazón de tamaño normal. Calcificaciones en arterias coronarias. Grandes vasos mediastínicos de trayecto y calibre normal. Placas de ateroma calcificadas del arco aórtico y aorta descendente. Tiroides de tamaño normal, con múltiples nódulos bilaterales, algunos con pequeñas calcificaciones. No se observan adenopatías mediastínicas ni hiliares ni axilares. Las lesiones osteoblásticas de los cuerpos vertebrales de T5, T9, T12 y L1 no muestran cambios significativos. No han aparecido nuevas lesiones óseas en el esqueleto torácico. Fractura compresiva del cuerpo vertebral de L1 con compromiso de la plataforma superior sin cambios.

Impresión:
Nódulos pulmonares subsólidos, de naturaleza indeterminada, que permanecen estables. Leves cambios fibróticos de ambos lóbulos inferiores, y en menor medida de lóbulo medio y língula, sin cambios. Nódulos tiroideos bilaterales. Lesiones osteoblásticas de cuerpos vertebrales estables.